Antecedentes clínicos: Obs neoplasia pulmonar.
Hallazgos: Tráquea y bronquios permeables. Pequeño traqueocele. Leves cambios cicatriciales en el lóbulo superior derecho en el segmento posterior y apical izquierdo, sin cambios al comparar el estudio previo Leve menor volumen en el lóbulo inferior izquierdo con densidades lineales de aspecto residual. No se observan focos de condensación o nódulos sospechosos. No se observa derrame pleural. Aorta torácica y arteria pulmonar de calibre conservado. Placas de ateroma en la pared aórtica principalmente en el cayado. Corazón de tamaño normal. No se observan linfonodos hiliares o mediastínicos mayores de 10 mm. Estructura ósea sin lesiones destructivas o infiltrativas.
Impresión diagnóstica: Examen sin hallazgos sugerentes enfermedad neoplásica en el tórax. Leves cambios cicatriciales apicales. Aterosclerosis aórtica.